Tomografía computada de tórax
Descripción de hallazgos: Árbol tráqueo-bronquial principal permeable. Engrosamiento difuso de las paredes bronquiales. Grandes vasos mediastínicos de trayecto y calibre normal. Pulmones sin imágenes de condensación ni nódulos. No se observa derrame pleural. No se observa linfonodos mediastínicos aumentados de tamaño. Corazón de tamaño normal. Aumento de densidad y de volumen de los planos cutáneo y adiposo subcutáneo de la pared torácica inferior izquierda y del cuadrante superior izquierdo del abdomen, pudieran corresponder a focos de contusión. No se observa colecciones líquidas. Sin lesiones óseas de carácter traumático o destructivo. Imagen de posible fractura antigua del tercio distal de la clavícula derecha, parcialmente visible en estos cortes.